INFORME DE TC DE TÓRAX

ANTECEDENTES CLÍNICOS:
Fibrosis pulmonar en tratamiento. Comparación: Tomografía del 4 de diciembre de 2018.

DESCRIPCIÓN DE HALLAZGOS:
Tráquea y bronquios permeables. Han disminuido las opacidades en vidrio esmerilado al comparar con estudio previo. Persiste el reticulado periférico con bronquiectasias por tracción y panal de predominio inferior. No han aparecido focos de condensación ni nódulos. Superficies pleurales normales. Aorta torácica de trayecto y calibre conservado. Aumento calibre de la arteria pulmonar. Corazón de tamaño normal. Linfonodos hiliares y mediastínicos normales. Estructura ósea sin lesiones.

IMPRESIÓN:
Enfermedad pulmonar intersticial fibrosa. Disminución del vidrio esmerilado periférico bilateral.